TC de tórax
Antecedentes clínicos de taquicardia persistente. Dolor abdominal postoperatorio. Obs TEP. Hallazgos. Se explora dirigidamente el territorio de la arteria pulmonar. Adecuada opacificación con el contraste. Todos los vasos presentan calibre normal, sin defectos endoluminales sugerentes de trombosis. No se observan áreas de condensación ni lesiones nodulares pulmonares. Arteria pulmonar de 22mm. Tráquea y bronquios permeables. No hay evidencias de derrame pleural. Corazón de tamaño normal. Aorta de calibre y trayecto normales. Tronco vasculares supraaórticos permeables. No se identifican adenopatías en mediastino. No se observa lesiones óseas destructivas.
Impresión: Examen sin evidencias de tromboembolismo pulmonar.